Descripción de hallazgos:
Tráquea y bronquios principales permeables y de calibre normal. En el parénquima pulmonar no se observan focos de condensación o signos de hemorragia pulmonar. Escasas imágenes de enfisema pulmonar. Superficies pleurales normales. Grandes de configuración y calibre conservado. Corazón de tamaño normal. No se observa linfonodos hiliares o mediastínicos aumentados de tamaño.

Impresión diagnóstica:
Examen sin hallazgos significativos.